Informe de TC de tórax

Descripción de hallazgos:
Pulmones hipoinsuflados. Árbol traqueobronquial principal permeable. Foco de condensación compatible con infarto pulmonar basal izquierdo de menor tamaño. Opacidad periférica bien delimitada apicoposterior de LSI, de menor tamaño que en estudios previos, compatible con evolución de infarto pulmonar. Atelectasias subsegmentarias bibasales y en língula. Derrame pleural izquierdo de leve menor extensión en la base, con mínimo neumotórax. Vasos mediastínicos y corazón sin variaciones con respecto a examen previo. Persiste el defecto anfractuoso que desde la rama izquierda se extiende a las ramas lobulares de la arteria pulmonar, sin cambios significativos. No se la ha agregado nuevos defectos. El tronco de arteria pulmonar mide 42 mm. Catéter venoso central yugular derecho con extremo distal insinuado en vena cava superior. Dos sondas enterales con extremo distal infradiafragmático. No se observan lesiones óseas traumáticas ni destructivas en el esqueleto toráxico.

Impresión:
Infartos pulmonares de LS e inferior izquierdos, con progresiva disminución de tamaño respecto a estudios previos. Derrame izquierdo laminar. Tromboembolismo persistente de rama izquierda de arteria pulmonar, no se demostró nuevos defectos. Signos de hipertensión pulmonar..